INFORME DE TC DE TÓRAX
HALLAZGOS: Tráquea y bronquios principales permeables y de calibre normal. En ambos pulmones se observa un compromiso parenquimatoso intersticial caracterizado por opacidades lineales irregulares de predominio cortical, mayor en las regiones inferiores asociado a aumento de densidad en vidrio esmerilado y algunas bronquioloectasias por tracción, hallazgos que son compatibles con una enfermedad pulmonar intersticial. No se observan focos de panalización. Escasos nodulillos que se observan en las regiones subpleurales asociados a las opacidades lineales descritas. No se observan focos de condensación. Granuloma calcificado en el lóbulo inferior derecho. Grandes vasos de configuración y calibre normal. Corazón de tamaño conservado. En la región inferior del mediastino y rodeando el esófago se observan estructuras de morfología nodular que pueden corresponder a circulación colateral, dado que existen signos de daño hepático crónico e hipertensión portal en los cortes visibles del abdomen.
IMPRESIÓN: Hallazgos compatibles con enfermedad pulmonar intersticial. Por su morfología puede corresponder a una neumonia intersticial no específica. Signos de daño hepático crónico e hipertensión portal con probable circulación colateral alrededor del esófago y en el abdomen.